Tomografía computada de tórax

Hallazgos:
Tráquea y bronquios principales permeables. Leve engrosamiento irregular de la pared traqueal, y algunas imágenes nodulares calcificadas en el bronquio izquierdo. No hay bronquiectasias ni lesiones nodulares endoluminales. Los pulmones se ven normalmente expandidos, con algunas bandas cicatriciales en el lóbulo inferior izquierdo. No observo derrame pleural ni pericárdico . La aorta y la arteria pulmonar son de calibre normal, no hay adenopatías mediastínicas. No hay derrame pleural, ni pericárdico.

Impresión:
Leve alteración parietal de la tráquea y los bronquios, pudiera corresponder a compromiso inicial de tráqueobroncopatía osteocondroplástica, se sugiere controlar.